Tomografía computada de tórax

Hallazgos:
Árbol tráqueo-bronquial principal permeable. Atelectasias subsegmentarias de la língula , lobulo medio y de ambas bases pulmonares. Nódulo sólido de 5 mm en el segmento posterior del lóbulo superior derecho. Condensacion periferica paracisural en el segmento posterior del lóbulo superior derecho. No se observa derrame pleural. Grandes vasos mediastínicos de trayecto y calibre normal. No se observa linfonodos mediastínicos aumentados de tamaño. Corazón de tamaño normal. Espondilosis dorsal.

Impresión:
Atelectasias subsegmentarias bilaterales y foco de condensación periférico del lobulo superior derecho. Nódulo pulmonar derecho de naturaleza indeterminada.